TC DE TÓRAX

HALLAZGOS:
Foco de condensación apical derecho y otros más pequeños en el lóbulo superior izquierdo, con broncograma aéreo. Leve derrame pleural bilateral de densidad líquida y sin signos de loculación. No se observa neumotórax. Dilatación de la aurícula izquierda. Pericardio sin alteraciones. Grandes vasos mediastínicos de trayecto normal. La arteria pulmonar se encuentra de calibre aumentado y mide 33 mm. Placas ateromatosas calcificadas del arco aórtico, vasos supra-aórticos y aorta descendente. Algunos linfonodos mediastínicos aumentados de tamaño, los mayores paratraqueales derechos de hasta 13 mm. También se identifican adenopatías cervicales bajas. Esqueleto torácico sin lesiones agresivas. Espondilosis dorsal.

IMPRESIÓN:
Imágenes de condensación multifocales de aspecto inflamatorio infeccioso (neumonía multifocal). Leve derrame pleural bilateral. Dilatación del tronco de la arteria pulmonar, que puede reflejar hipertensión pulmonar. Cardiomegalia. Ateromatosis aórtica y de vasos supra-aórticos.